TC de tórax
Hallazgos: Tráquea y bronquios principales permeables. Impactaciones mucosas en bronquios posterobasales de los lóbulos inferiores. Leve engrosamiento bronquial de predominio central. No se observa nódulos sospechosos. Micronódulos mal definidas centrolobulillares de predominio periférico en lóbulos superiores. No se observa focos de condensación pulmonar. Enfisema centrolobulillar leve. Superficie pleural y pericárdica sin alteraciones. Corazón de tamaño normal. Calcificaciones en arterias coronarias. Aorta y grandes vasos mediastínicos de trayecto y calibre normales. Ateromatosis aortica. No se identifica linfonodos mediastínicos ni hiliares mayores de 10 mm. Espondilosis multisegmentaria, mayor en vertebras cervicales. No se observa lesiones óseas destructivas. Leve aumento de tamaño de la glándula tiroides.
Impresión: Leve enfisema centrolobulillar y signos de bronquiolitis respiratoria, posiblemente relacionados al habito tabáquico. Ateromatosis aortocoronaria.